Tomografía computada de tórax
Hallazgos: Examen técnicamente adecuado, con buena opacificación de la arteria pulmonar y sus ramas. Artefacto de movimiento y adquisición en espiración. No se observan defectos de llene en el árbol arterial pulmonar compatibles con trombos. Tronco de la arteria pulmonar de 30 mm de diámetro. Cámaras cardiacas de tamaño conservado, con relación VD/VI < 1. Pericardio sin alteraciones. Grandes vasos mediastínicos sin alteraciones. No se observan linfonodos mediastínicos aumentados de tamaño. Mínimo derrame pleural laminar derecho Árbol traqueo-bronquial principal permeable. Atelectasia de gran parte del lóbulo inferior derecho y atelectasias subsegmentarias basales y apicoposterior izquierdas. No se observa focos de condensación ni nódulos sospechosos. Se ha retirado la sonda enteral. Resto del estudio sin cambios.
Impresión diagnóstica: Examen sin evidencias de tromboembolismo pulmonar. Atelectasia del lóbulo inferior derecho y subsegmentarias a izquierda. Derrame pleural laminar derecho.